TC de tórax
Antecedentes: Fibrosis pulmonar. No se dispone de estudios previos para comparar.
Hallazgos: Vía aérea permeable. Signos de enfermedad pulmonar intersticial caracterizada por retículo y bronquiectasias por tracción de predominio inferior y algunos focos de panalización, particularmente en el lóbulo inferior derecho. No se observan focos de condensación, nódulos mayores de 5 mm o signos de atrapamiento aéreo. Pleura normal. Dilatación de aorta descendente distal con diámetro máximo de 37 mm. La aorta ascendente mide 39 mm y la descendente proximal 34 mm. Aterosclerosis aórtica y coronaria. Arteria pulmonar de calibre normal. Corazón normal. Linfonodos hiliares y mediastínicos de tamaño normal. Esófago de grosor conservado. Cambios degenerativos de columna dorsal. Hallazgos sugerentes de daño hepático crónico. Quiste renal izquierdo.
Impresión: Enfermedad pulmonar intersticial con patrón de neumonía intersticial usual. Aterosclerosis aórtica y coronaria. Aneurisma de aorta descendente.